TOMOGRAFÍA COMPUTADA DE TÓRAX

HALLAZGOS:
Vía aérea principal permeable. No se observa focos de condensación ni nódulos pulmonares de carácter sospechoso. Calcificaciones pulmonares pequeñas periféricas bilaterales, mayores en el lóbulo inferior izquierdo, la mayoría ramificadas. Superficie pleural lisa, sin derrame. Bandas atelectásicas basales izquierdas. Grandes vasos mediastínicos permeables y de calibre normal. Placas de ateroma predominantemente hipodensas parietales aórticas. Corazón de tamaño normal. Calcificaciones coronarias. No se observa derrame pericárdico. Hernia hiatal por deslizamiento. Linfonodos de tamaño normal. Calcificaciones tenues en músculos de la cintura escapular y dermo-epidérmicas torácicas anteriores. Alteración difusa de la densidad ósea, posiblemente contexto de nefropatía crónica, con fusión de séptimo y octavo cuerpos vertebrales dorsales. Nódulos hipodensos en la cabeza humeral derecha y otro más pequeño la cabeza humeral izquierda, posiblemente tumores pardos, sin cambios. Clip metálico en situación paratiroidea derecha.

IMPRESIÓN DIAGNÓSTICA:
Osificaciones dendriformes pulmonares bilaterales, pudieran estar en contexto de nefropatía crónica. Ateromatosis aortocoronaria. Signos de osteodistrofia renal. Hernia hiatal.